TC DE TÓRAX

DESCRIPCIÓN DE HALLAZGOS:
Tubo traqueal bien posicionado. Tráquea y bronquios principales permeables, contenido hipodenso sugerente de secreciones, ocupando parcialmente el bronquio derecho. Pulmones poco insuflados, con atelectasia pasiva de ambos lóbulos inferiores, y atelectasias subsegmentarias en lóbulo medio y língula, leve enfisema en lóbulos superiores. Area de pobreza vascular que compromete parte del lóbulo superior izquierdo, probablemente reflejando bronquiolitis obliterativa. No observo evidencias de enfermedad pulmonar difusa fibrosa. Leve derrame pleural bilateral. Arteria pulmonar aumentada de calibre, mide 45 mm. Corazón de tamaño globalmente aumentado. Calcificaciones coronarias, signos de cirugía de re-vascularización coronaria. Vía venosa izquierda con extremo distal de catéter en tronco venoso izquierdo. Sonda enteral con extremo distal dirigido hacia el abdomen.

IMPRESIÓN:
Leve enfisema. Signos de bronquiolitis obliterativa especialmente el lóbulo superior izquierdo. Signos de hipertensión pulmonar. Cardiomegalia global, cardiopatía coronaria operada. Derrame pleural bilateral de leve cuantía, condensación atelectásica de lóbulos inferiores.